TC de tórax

Descripción de hallazgos:
Tráquea y bronquios permeables, de calibre conservado. Moderado enfisema centro lobulillar y paraseptal mayor en los lóbulos superiores. Al comparar con estudio anterior ha disminuido el número de nódulos pulmonares visibles. Los de mayor tamaño se ubican en el segmento posterior del lóbulo inferior derecho y segmento basal lateral del lóbulo inferior izquierdo, ambos sin variaciones, miden 5 y 4 mm. de diámetro. No se observan focos de condensación ni signos inflamatorios de la vía aérea distal. Grandes vasos de trayecto y calibre conservado. Corazón de tamaño normal. Pericardio sin alteraciones. Linfonodos hiliares y mediastínicos normales. Glándula tiroides prominente.

Impresión:
Disminución del número de nódulos pulmonares visibles al comparar con estudio anterior. Nódulos de mayor tamaño sin variaciones. Moderado enfisema pulmonar.